Informe de TC de tórax
Hallazgos: Vía aérea principal permeable, con secreciones en la tráquea. No se observa focos de condensación ni nódulos mayores de 5 mm. No se observa derrame pleural. Grandes vasos mediastínicos permeables y de calibre normal. Corazón de tamaño normal. No se observa derrame pericárdico. Linfonodos mediastínicos de tamaño normal. Esqueleto torácico sin lesiones traumáticas destructivas.
Impresión: Sin evidencias de diseminación secundaria.